Hallazgos: Examen técnicamente adecuado, con buena opacificación de la arteria pulmonar y sus ramas. Arteria para el segmentos medial y lateral del lóbulo medio presentan defecto de llene endoluminal. Tronco de la arteria pulmonar de 24 mm de diámetro. Cámaras cardiacas de tamaño conservado, con relación VD/VI < 1. Grandes vasos mediastínicos sin alteraciones. No se observan linfonodos mediastínicos aumentados de tamaño. Leve cantidad de derrame pleural bilateral. Árbol traqueo-bronquial principal permeable. Pulmones adecuadamente insuflados, sin imágenes de condensación ni nódulos mayores a 6 mm. Atelectasias pasivas basales bilaterales. Esqueleto torácico con cambios degenerativos multisegmentarios. Ascenso gástrico hacia el mediastino, que alcanza los 71 mm de diámetro mayor, medido en eje axial, con anastomosis amplia y permeable. Hideoneumotórax izquierdo con tubo de drenaje pleural ingresando por el aspecto antero lateral del hemitórax ipsilateral, con extremo distal en el aspecto posterior de la base izquierda. Asociado a él se observan leve cantidad de enfisema de las partes blandas de la pared torácica adyacente. De cantidad de derrame pleural derecho. Leve cantidad de neumomediastino. En los segmentos abdominales visible se observa pequeña burbuja de en el aspecto no dependiente del abdomen, que podría corresponder a neumoperitoneo.
Impresión: Pequeño defecto de llene periferico de rama segmentaria para el lóbulo medio según lo descrito que impresiona en contexto de tromboembolismo pulmonar , sin signos de sobrecarga ventricular. Hidroneumotórax izquierdo de moderada cuantía, con tubo de drenaje pleural en segmento basal posterior. Leve cantidad de neumomediastino y enfisema de partes blandas de la pared torácica izquierda. Derrame pleural derecho leve.